Hallazgos: Árbol traqueo-bronquial principal permeable. Atelectasias subsegmentarias en el lóbulo medio. Pequeño quiste pulmonar subpleural, de 15 mm, ubicado en el segmento basal anteromedial del lóbulo inferior izquierdo, inespecífico. No se observa focos de condensación ni nódulos pulmonares mayores a 5 mm. No se observa derrame pleural ni pericárdico. Corazón de tamaño normal. Grandes vasos mediastínicos de trayecto y calibre conservados. Ateromatosis aorta. No se observa linfonodos mediastínico mayores a 10 mm. Artrodesis de L4-L5 con barras de fijación posteriores y tornillos transpedunculares.
Impresión: Ateromatosis aórtica.